Tomografía computada de tórax

Hallazgos:
Árbol traqueo bronquial principal permeable. No se observa foco de condensación. Nódulo de 6 mm de diámetro en el segmento lateral del lóbulo medio. No se observa derrame pleural. Cámaras cardiacas de tamaño normal. Derrame pericárdico laminar. Tronco de la arteria pulmonar en límite normal superior. Línea venosa insinuándose en aurícula derecha.

Impresión:
Pequeño nódulo pulmonar de naturaleza indeterminada.